INFORME DE TC DE TÓRAX
DESCRIPCIÓN DE HALLAZGOS: Vía aérea principal permeable. No se observa imágenes de condensación. No se observa derrame pleural. Grandes vasos mediastinos de trayecto y calibre normales, permeables. Corazón de tamaño normal. Linfonodos mediastínicos e hiliares de tamaño normal.
IMPRESIÓN: Examen sin evidencias de diseminación intratorácica de enfermedad de base.